TC de tórax
Hallazgos: Se logra adecuado contraste a nivel de arteria pulmonar y ramas segmentarias. Se observan defecto de llene sugerente de trombo en rama anteromedial del LII. Arteria pulmonar a nivel de la bifurcación de calibre normal. Cámaras cardiacas de tamaño normal, sin desviación de septo y con relación VD/VI menor a 1. Árbol tráqueo-bronquial principal permeable. Grandes vasos mediastínicos de trayecto y calibre normal. Pulmones bien insuflados, sin imágenes de condensación ni nódulos. Banda atelectasica basal derecha y en lobulo medio. No se observa derrame pleural. No se observa linfonodos mediastínicos aumentados de tamaño. Defecto diafragmático posterior izquierdo con herniacion del tejido adiposo. Calcificaciones parietales en aorta descendente. En cortes abdominales altos destaca vesícula con contenido hiperdenso que pude corresponder a barro biliar o microlitiasis.
Impresión: Trombo embolismo pulmonar segmentario izquierdo, sin signos de sobrecarga cardiaca derecha. Hernia de Bochdaleck